TC de tórax
Hallazgos: En EL presente control se observa mayor compromiso condensante del lóbulo inferior derecho con presencia de broncograma aereo. Han aparecido focos de relleno en el lóbulo medio y condensación franca en el segmento posterior del superior derecho así como condensación del lóbulo inferior izquierdo. Derrame subpleural bilateral de predominio derecho. Corazón de tamaño normal sin derrame pericardico. Traquea y bronquios principales permeables y de calibre normal.